Informe de TC de tórax
Hallazgos: Se logra adecuado contraste a nivel de arteria pulmonar y ramas segmentarias. No se observan defectos de llene sugerentes de trombos. Arteria pulmonar a nivel de la bifurcación de calibre normal, con diámetro de 24 mm. Cámaras cardiacas de tamaño normal, sin desviación de septo y con relación VD/VI menor a 1. Pericardio sin alteraciones. Árbol tráqueo-bronquial principal permeable. Grandes vasos mediastínicos de trayecto y calibre normal. Pulmones bien insuflados, sin imágenes de condensación. Opacidad lineal subpleural basal posterior del lóbulo inferior derecho. No se observa derrame pleural. No se observa linfonodos mediastínicos aumentados de tamaño. Linfonodo hiliar derecho de 8 mm.
Impresión: Examen negativo para tromboembolismo pulmonar.